TC de tórax

Descripción de hallazgos:
Árbol traqueo-bronquial permeable. Engrosamiento bronquial principal bilateral difuso. No se observa imágenes de condensaciones. Nódulo de 5 mm en el segmento superior de LII (imagen 196), sin cambios. No se observa nuevos nódulos. Las opacidades nodulares centrolobulillares de los lóbulos superiores de predomino derecho no presentan variaciones significativas posiblemente correspondan a bronquiolitis respiratoria. No se observa derrame pleural ni pericárdico. Corazón de tamaño normal. Grandes vasos mediastínicos de calibre y trayecto conservados. Placas de ateroma parcialmente calcificadas parietales aórticas. Las adenopatías hiliares derechas, paratraqueales inferiores derechas e izquierdas y subcarinal de similar tamaño. Adenopatía paratraqueal superior derecha de leve menor tamaño (mide 7 mm, previamente 10 mm). Adenopatía cervical inferior izquierda sin cambios. Esqueleto sin lesiones traumáticas ni destructivas.

Impresión:
Nódulo pulmonar izquierdo estable en tamaño. Adenopatías mediastínicas de similar tamaño respecto a examen previo.